Informe de TC de tórax
Hallazgos: Árbol tráqueo bronquial principal permeable, con fenómenos de impactación mucosa en el lóbulo medio y la língula asociado a leves bronquiectasias y bandas parenquimatosas de aspecto cicatricial. Los nódulos pulmonares descritos en exámenes previos no presentan cambios en cuanto a tamaño ni número. El mayor en el lóbulo superior derecho de 5 mm (imagen 55). Enfisema centro-lobulillar y paraseptal sin cambios. Superficies pleurales y pericardio sin alteraciones. Corazón de tamaño normal. Grandes vasos mediastínicos de calibre y trayecto habituales. Calcificaciones parietales aórticas. Pequeño aneurisma sacular en el cayado aórtico de 8 mm y que no presenta variaciones en los controles. El diámetro aórtico incluyendo el aneurisma a este nivel es de 3 cm. No se identifican linfonodos mediastínicos aumentados de tamaño. Esqueleto torácico sin lesiones infiltrativas. Reservorio de quimioterapia pectoral derecho con extremo distal de catéter en vena cava superior.
Impresión diagnóstica: Nódulos pulmonares bilaterales sin cambios en número ni tamaño respecto a estudios previos. Enfisema pulmonar leve. Pequeño anerurisma sacular del cayado aórtico sin cambios en los controles.